Descripción de hallazgos:
Árbol traqueo-bronquial principal permeable. Escasas secreciones en bronquio fuente derecho y algunas imágenes de impactación mucosa de la vía aérea distal del campo pulmonar ipsilateral. No se observan imágenes de condensación ni nódulos sospechosos. Superficies pleurales y pericardio sin alteraciones. Corazón de tamaño normal. Grandes vasos mediastínicos de calibre y trayecto normales. Pequeñas placas parietales calcificadas en arco y aorta descendente. No se observan linfonodos mediastínicos aumentados de tamaño. Esqueleto torácico sin lesiones agresivas evidentes.

Impresión:
Escasas imágenes de impactación mucosa de la vía aérea distal, posiblemente residual. Ateromatosis aórtica leve.